TC DE TÓRAX
HALLAZGOS: Árbol traqueo-bronquial principal permeable. Bronquiectasia varicosa ápicoposterior izquierda, sin cambios. Cisura accesoria horizontal izquierda. No se observan imágenes de condensación. Pequeñas opacidades en vidrio esmerilado izquierdas (imagen 57 y 101), sin cambios. Lesiones quísticas en el segmento posterior del LSD (imagen 111), apicoposterior del LSI adyacente a bronquiectasia (imagen 97), lateral del LM (imágenes 124 y 203), lingular (imágenes 115 y 200), basal lateral del LID (imagen 242), superior (imagen 146), basal posterior (imagen 262) y lateral (imagen 197) del LII, esta última asociada a un nódulo de similares características respecto a estudios previos. Nódulo de 3 mm del segmento posterior del lóbulo superior derecho (imagen 88), estable. No han aparecido nuevos nódulos ni quistes pulmonares. Superficies pleurales sin alteraciones. Corazón de tamaño normal, sin derrame pericárdico. Grandes vasos mediastínicos de trayecto y calibre normales. No se observan linfonodos mediastínicos ni axilares aumentados de tamaño. Reservorio de quimioterapia en región pectoral derecha con extremo distal del catéter en unión cavo atrial. Clips quirúrgicos retrocrurales derechos. Esqueleto torácico sin lesiones de aspecto agresivo.
IMPRESIÓN: Estabilidad de las lesiones quísticas pulmonares bilaterales y en vidrio esmerilado izquierdas.